TC de tórax
Hallazgos: Árbol tráqueo-bronquial principal permeable. Grandes vasos mediastínicos de trayecto y calibre normal. Calcificaciones parietales de la aorta y de arterias coronarias. Pulmones bien insuflados, sin imágenes de condensación. Nódulo de 4 mm en el lóbulo medio parcialmente adosado a la pleura, con un vaso aferente. Nódulo de 5 mm en el segmento apical del LSD. Opacidad nodular cisural izquierda de 4 mm. Múltiples nódulos de menos de 3 mm. en lóbulos superiores. No se observa derrame pleural. No se observa linfonodos mediastínicos aumentados de tamaño. Corazón de tamaño normal. Las imagenes de abdomen superior muestran cambios postquirurgicos y un Nódulo subdiafragmatico izquierdo 19 mm.
Impresión diagnóstica: Nódulo pulmonar en el lóbulo medio de aspecto benigno. Nódulos pulmonares bilaterales de naturaleza indeterminada. La opacidad nodular paracisural izquierda probablemente corresponde a imagen descrita en informe previo y no habría variado. Nódulo subdiafragmatico sugerente de bazo accesorio. Ateromatosis aórtica y de arterias coronarias.